Informe de TC de tórax
Hallazgos: Se obtiene adecuado contraste de la arteria pulmonar y sus ramas principales. El diámetro de la arteria pulmonar es de 27 mm. previo a su bifurcación. No se identifican defectos de llene sugerente a trombos, ni tampoco en sus ramas. Corazón de tamaño aumentado en forma difusa. Múltiples adenopatías mediastínicas aorto-pulmonares, pre-traqueales y paraesofágicas e hiliares, estas últimas de hasta 20 mm. También se observan adenopatías axilares aumentadas en número. Aorta de trayecto y calibre habitual. Placas de ateroma cálcico a nivel del cayado. Arbol tráqueo bronquial principal permeable con tubo de traqueostomía cuyo extremo distal se ubica a 30 mm. de la carina. Moderado derrame pleural bilateral asociado a atelectasias bibasales de los segmentos posteriores. Vidrio esmerilado difuso en contexto de escasa inspiración pulmonar. Extenso enfisema de la línea media en relación al área quirúrgica. Sonda enteral con su extremo distal al estómago.
Impresión: Examen negativo para TEP. Moderado derrame pleural bibasal asociado a atelectasias segmentarias bibasales. Adenopatías mediastínicas, hiliares y axilares. Cardiomegalia.